TC de tórax
Descripción de hallazgos: Examen técnicamente adecuado, con buena opacificación de la arteria pulmonar y sus ramas. No se observan defectos de llene en el árbol arterial pulmonar compatibles con trombos. Tronco de la arteria pulmonar diámetro normal, mide hasta 26 mm. Cámaras cardiacas de tamaño conservado, con relación VD/VI menor a 1. Corazón de tamaño normal. Algunas calcificaciones en vasos coronarios. No se observa derrame pleural. Pericardio sin alteraciones. Grandes vasos mediastínicos de trayecto y calibre normales. Árbol traqueo-bronquial principal permeable. No se observa imágenes de condensación. Tenues opacidades en vidrio esmerilado peribroncovasculares en lóbulos inferiores, sin cambios. Opacidades lineales y en banda de aspecto atelectásicas en língula. Opacidades subpleurales lineales bilaterales en regiones dependientes de lóbulos inferiores. No se aprecian linfonodos mediastínicos mayores de 10 mm de diámetro menor. Esqueleto torácico sin lesiones traumáticas ni destructivas evidentes.
Impresión: Examen sin evidencia tromboembolismo pulmonar. Escasas opacidades en lóbulos inferiores de predominio peribroncovascular, posiblemente de origen inflamatorio. Ateromatosis aorto-coronaria.